Informe de TC de tórax

Hallazgos:
Tráquea y bronquios principales permeables. Traqueocele postero- lateral derecho en el tercio superior de la tráquea. No se observan focos de condensación. Atelectasias del segmento basal posterior del lóbulo inferior izquierdo y del segmento medial del lóbulo medio. Nódulo sólido de 6 mm localizado en el segmento apicoposterior del lóbulo superior izquierdo (imagen 53) Calcificaciones pleurales basales derechas pequeños, inespecíficas. No se observa derrame pleural ni pericárdico. Corazón de tamaño normal. Grandes vasos mediastínicos permeables y de calibre conservado. Ateromatosis aórtica, con placas no calcificadas de superficie irregular en arco y aorta descendente. Ateromatosis coronaria. No se observaron adenopatías. Linfonodos calcificados mediastínicos e hiliares derechos. No se identifican lesiones óseas traumáticas ni infiltrativas.

Impresión:
Nódulo sólido pulmonar apical izquierdo, indeterminado. Se sugiere controlar dentro de 6 a 12 meses. Ateromatosis aórtica y coronaria, con placas de superficie ulcerada en arco y aorta descendente.